TC de tórax
Hallazgos: Examen técnicamente adecuado, con buena opacificación de la arteria pulmonar y sus ramas. No se observan defectos de llene en el árbol arterial pulmonar compatibles con trombos. Tronco de la arteria pulmonar de 28 mm de diámetro. Cámaras cardiacas de tamaño conservado, con relación VD/VI < 1. No se observa derrame pericárdico Grandes vasos mediastínicos sin alteraciones. Línea venosa central yugular derecha, con extremo distal en vena cava superior Adenopatías paratraqueales, subcarinales y subaórticas de hasta 12mm., sin variaciones significativas. Leve neumotórax apical derecho con tubo de pleurostomia ingresando por tercio medio del hemitorax ipsilateral asociado a mínimo enfisema de partes blandas. Leve derrame pleural derecho y laminar a izquierda. Árbol traqueo-bronquial principal permeable. Tubo endotraqueal con extremo distal a 45 mm de la carina. Persisten opacidades parcheadas bilaterales, las que impresionan mantener similar cantidad y distribución.. No se han agregado nuevos focos de condensación. Esqueleto torácico sin lesiones traumáticas ni infiltrativas evidentes. Sonda enteral con extremo distal en estomago.
Impresión: Examen sin evidencias de tromboembolismo pulmonar. Leve neumotorax apical derecha con tubo de pleurostomia bien posicionado Opacidades multifocales bilaterales sin cambios significativos.